Tomografía computada de tórax

Hallazgos:
Árbol traqueo-bronquial principal permeable. Múltiples nódulos pulmonares bilaterales de distribución difusa, el de mayor tamaño en segmento apicoposterior del LSI, que mide 10 mm. Nódulo en vidrio esmerilado en segmento basal posterior del LID (imagen 99), subpleural, que mide 6 mm. Opacidad reticular basal derecha. Superficies pleurales y pericardio sin alteraciones. Corazón de tamaño normal. Grandes vasos mediastínicos de trayecto y calibre normales. No se observan linfonodos mediastínicos aumentados de tamaño. Esqueleto torácico sin lesiones traumáticas ni infiltrativas evidentes.

Impresión:
Múltiples nódulos pulmonares bilaterales compatibles metástasis.